HALLAZGOS: Árbol traqueo-bronquial principal permeable. No se identifican focos de condensación ni nódulos sospechosos. No se observa derrame pleural ni pericárdico. Pequeña adenopatía prevascular de 8 mm, inespecífica. No se observa otros linfonodos mediastínicos, hiliares ni axilares aumentados de tamaño. Grandes vasos mediastínicos de trayecto y calibre normal. Corazón de tamaño normal. No se identifican lesiones óseas traumáticas ni destructivas en el esqueleto torácico.
IMPRESIÓN: Estudio torácico sin hallazgos patológicos significativos.